TC DE TÓRAX

HALLAZGOS:
Árbol traqueo-bronquial principal permeable. Pulmones sin focos de condensación ni nódulos sospechosos. Bandas atelectásicas basales izquierdas. Derrame laminar bilateral. Corazón de tamaño normal. Pericardio sin alteraciones. Grandes vasos mediastínicos de calibre y trayecto normales. Como variante anatómica se observa nacimiento de la arteria carótida izquierda desde el tronco braquiocefálico y arteria vertebral izquierda del arco aórtico. Placas ateromatosas calcificadas aórticas y de vasos coronarios. No se observan linfonodos mediastínicos aumentados de tamaño. Esqueleto torácico sin lesiones traumáticas ni infiltrativas evidentes. Cambios postquirúrgicos de mastectomía parcial izquierda, con enfisema en región pectoral y tubo de drenaje en tejido mamario. Lesión de estirpe lipomatosa bajo el musculo dorsal ancho a derecha.

IMPRESIÓN:
Examen sin evidencia de diseminación intratorácica de primario conocido. Derrame pleural laminar bilateral. Ateromatosis aórtica y coronaria.